Descripción de hallazgos:
Hipoinsuflación pulmonar y artefacto de movimiento respiratorio. Vía aérea principal permeable. Nódulo sólido de 8 mm en el segmento posterior de lóbulo superior derecho (imagen 121). Opacidades en vidrio esmerilado en la regiones posteriores de los lóbulos inferiores y bandas atelectásicas bibasales, posiblemente hipoventilatorias. No se observa derrame pleural ni pericárdico. Leve dilatación de la aurícula derecha. Grandes vasos mediastínicos permeables y de calibre normal. No se observan linfonodos mayores de 10 mm. No se identifican lesiones óseas de aspecto agresivo.

Impresión:
Nódulo pulmonar en el lóbulo superior derecho, inespecífico. Leve dilatación de la aurícula derecha.